Tomografía computada de tórax

Hallazgos:
Árbol tráqueo bronquial principal permeable. A nivel parenquimatoso se observa opacidades reticulares difusas de distribución principalmente subpleural, con un gradiente ápico basal, siendo más evidentes en ambos recesos costofrénicos posteriores, asociadas a imágenes de panal, también de distribución subpleural y bibasal, y a bronquiectasias por tracción, tanto cilíndricas como varicosas, más evidentes en las bases pulmonares. No se observan signos de atrapamiento aéreo significativo. Foco de relleno alveolar periférico en el segmento basal posterior del lóbulo inferior derecho. No se observa imágenes de condensación ni nódulos de carácter sospechoso. Superficies pleurales y pericardio sin alteraciones. Corazón de tamaño normal. Placas calcificadas en arterias coronarias. Grandes vasos mediastínicos de trayecto y calibre normales. Tronco de la arteria pulmonar de 26 mm de diámetro. Placas calcificadas en arco aórtico, vasos supraaórticos y en aorta descendente. No se observa linfonodos mediastínicos de tamaño aumentado. Esqueleto torácico sin lesiones destructivas evidentes. Pequeña hernia hiatal.

Impresión diagnóstica:
Hallazgos compatibles con una enfermedad intersticial fibrosa con patrón UIP. Pequeño foco de condensación basal derecho que puede estar en contexto de su enfermedad o corresponder a un compromiso infeccioso. Se sugiere controlar. Ateromatosis aorto-coronaria.